Hallazgos:
Tubo traqueal con su extremo distal a 4,5 cm de la carina, la tráquea no muestra evidencias de discontinuidad en su pared ni hay gas peritraqueal en el mediastino. Secreciones ocupando parcialmente el lumen de la tráquea y el bronquio izquierdo y completamente el lumen del bronquio interlobar derecho, hay consolidación del lóbulo medio e inferior derechos con broncograma mucoso. Pequeños focos de relleno alveolar en lóbulo superior derecho. Condensación atelectásica del lóbulo inferior izquierdo. En el presente control se observa mínimo derrame pleural derecho, y leve derrame a izquierda, con un espesor de aproximadamente 1 cm y sin realce de las hojas pleurales. La aorta torácica de calibre normal, tortuosa. Arteria pulmonar de calibre conservado. Drenajes pleurales que ingresan por vía intercostal y tienen su extremo distal hacia posterior a derecha y hacia medial y apical a izquierda. Elevación de ambos hemidiafragmas por ascitis abdominal. No observo neumotórax. Adenopatías mediastínicas paratraqueales superiores y subcarinales. Derrame pleural leve, con un componente hiperdenso hacia la pared diafragmática que debe corresponder a componente hemático. La colección retroesternal que se ha descrito en estudio previo actualmente mide aproximadamente 7 x 2,5 cm, es espontáneamente hiperdensa y no presenta realce con la inyección de contraste, por lo que impresiona corresponder a un hematoma en resolución.

Impresión diagnóstica:
Colección retroesternal con características sugerentes de un hematoma en resolución. Ocupación de un bronquio interlobar derecha, extensa consolidación del lóbulo medio e inferior derechos, y parcial del lóbulo superior derecho, mayor que en estudio previo. Condensación atelectásica en lóbulo inferior izquierdo. Mínimo derrame.